Descripción de hallazgos: Tráquea permeable. Condensación del segmento posterior del LSD que extiende al hilio pulmonar y al mediastino medio, en continuidad con conglomerados adenopáticos hiliar derecho, subcarinal, paratraqueales inferior derecho y prevascular derecho, esta masa es de densidad heterogénea y disminuye significativamente el calibre de las estructuras broncovasculares del lóbulo superior derecho, amputando la arteria para el segmento apical. Además cruza la línea media rodeando el segmento proximal del bronquio fuente izquierdo, contacta el tercio medio del esófago y la aurícula izquierda, sin un claro plano de clivaje con estas estructuras. La masa comprime y desplaza las estructuras del mediastino hacia la izquierda y comprime la porción más craneal de la vena cava superior, la que se encuentra permeable. Signos de invasión tumoral de la vena innominada, previo a la desembocadura. No se visualiza el cayado de la vena ácigos. Múltiples nódulos sólidos de distribución azarosa en todos los segmentos pulmonares, de distintos tamaños, el mayor de 10mm en el segmento lateral del LM. Engrosamiento septal y del intersticio axial en el pulmón derecho nodular, de predominio en el lóbulo superior. Adenopatías cervicales inferiores derechas, en cadena mamaria interna derecha, hiliares izquierdas y para-aórticas de hasta 13 mm. Cambios de aspecto post actínico en la región medial del lóbulo superior izquierdo. Superficies pleurales y pericardio sin alteraciones. Corazón de tamaño normal. Calcificación del anillo valvular mitral. Ateromatosis aortocoronaria, con placas hipodensas de superficie irregular en el arco aórtico y origen de los troncos supraaórticos. Esqueleto torácico sin lesiones ósea infiltrativas. Nódulos hipodensos tiroideos bilaterales, los mayores a derecha de hasta 11 mm. Cambios post tratamiento en la mama izquierda.
Impresión diagnóstica: Masa pulmonar del lóbulo superior derecho, según lo descrito, con extensión al hilio ipsilateral y al mediastino, de aspecto neoplásico. Adenopatías cervicales inferiores, hiliares y mediastínicas bilaterales y nódulos pulmonares bilaterales compatibles con implantes secundarios. Signos de linfangitis carcinomatosa pulmonar derecha. Ateromatosis aortocoronaria. Nódulos tiroideos.